Descripción de hallazgos:
Árbol tráqueo-bronquial principal permeable. Grandes vasos mediastínicos de trayecto y calibre normal. Pulmones bien insuflados, sin imágenes de condensación. Opacidades posteriores en ambos lóbulos inferiores de carácter hipoventilatorio. Nódulo pulmonar de 2 mm en segmento posterior de LSD. Nódulo subpleural de 5 mm en segmento posterior de LII. No se observa derrame pleural. No se observa linfonodos mediastínicos aumentados de tamaño. Corazón de tamaño normal.

Impresión:
Pequeños nódulos pulmonares de naturaleza indeterminada.